TC de tórax

Hallazgos:
Artefacto de movimiento, particularmente hacia las bases, lo que limita la evaluación del examen. Buena opacificación de la arteria pulmonar y sus ramas, no se observa defectos de llene en el árbol arterial pulmonar compatibles con trombos. El tronco de la arteria pulmonar mide 31 mm de diámetro. Los restantes grandes vasos mediastínicos son de trayecto y calibre habitual. Cámaras cardiacas de tamaño conservado, con relación VD/VI < 1. Pericardio sin alteraciones. No se observa linfonodos mediastínicos aumentados de tamaño. Derrame pleural izquierdo laminar. Arbol traqueo-bronquial principal permeable. No se observan imágenes de condensación, opacidades en vidrio esmerilado ni nódulos pulmonares. Algunas opacidades reticulares posteriores bilaterales, que puede estar dado por hipoventilación. Atelectasias subsegmentarias bibasales y lingular inferior. Esqueleto torácico sin lesiones de aspecto agresivo. Colecistolitiasis y leve edema perirrenal izquierdo.

Impresión:
Examen sin evidencia de tromboembolismo pulmonar ni neumonía. Mínimo derrame pleural izquierdo. Dilatación del tronco de la arteria pulmonar. Colecistolitiasis y leve edema perirrenal izquierdo.